Tomografía computada de tórax
Descripción de hallazgos: Examen técnicamente adecuado, con buena opacificación de la arteria pulmonar y sus ramas. Se observa un pequeño defecto de llene parcial periférico de la ratería para el segmentos anterior del lóbulo superior derecho, con repermebilización distal. Tronco de la arteria pulmonar de 28 mm de diámetro. Cámaras cardiacas de tamaño conservado, con relación VD/VI < 1. Grandes vasos mediastínicos sin alteraciones. No se observan linfonodos mediastínicos aumentados de tamaño. Superficies pleurales y pericardio sin alteraciones. Árbol traqueo-bronquial principal permeable. Patrón en mosaico pulmonar bilateral, con opacidades bilaterales en vidrio esmerilado de distribución algo parcheada asociadas a leve retículo y algunas bronquiolectasias por tracción, de predominio periférico. No se observa panalización. No se observa nódulos pulmonares de aspecto sospechosos. Nódulos bilaterales calcificados, el mayor en el lóbulo inferior izquierdo de 5 mm. Esqueleto torácico sin lesiones traumáticas ni infiltrativas evidentes. Catéter venosos en vena cava superior. Sonda enteral con extremo en estómago.
Impresión: Tromboembolismo pulmonar de aspecto crónico del segmento anterior del LSD, parcialmente recanalizado Signos de enfermedad pulmonar intersticial, con algunos elementos de fibrosis.